Hallazgos:
Examen con adecuada opacificación de la arteria pulmonar y sus ramas. No se observan defectos de llene en el árbol arterial pulmonar compatible con trombos. Tronco de la arteria pulmonar mide 27 mm. Cámaras cardíacas de tamaño conservado, con relación VD - VI menor a 1. Grandes vasos mediastínicos sin alteraciones. Como variante anatómica se evidencia la emergencia de la arteria carótida izquierda del tronco braquiocefálico. Ateromas calcificados de pared aórtica, y de arteria coronaria izquierda. Arteria coronaria derecha de menor desarrollo. No se observan linfonodos mediastínicos aumentados de tamaño. Superficies pleurales y pericardio sin alteraciones. Árbol traqueo bronquial principal permeable. Múltiples nódulos pulmonares sólidos, con tenue halo en vidrio esmerilado, los de mayor tamaño en lóbulos inferiores, de distribución peribroncovascular. Atelectasia parcial del LID y bandas atelectásicas subsegmentarias basales izquierdas. No se observa derrame pleural. No se observan lesiones destructivas en el esqueleto torácico. Pequeña calcificación del tendón del músculo supraespinoso.

Impresión:
Examen sin evidencia de tromboembolismo pulmonar. Múltiples nódulos pulmonares sugerentes de implantes secundarios. Atelectasia parcial del LID.